INFORME DE TC DE TÓRAX
Antecedentes clínicos son de: Ca de colon etapa IV. Carcinomatosis peritoneal. Se compara con estudio previo del 29/10/2019. Tráquea y bronquios principales permeables. No han aparecido focos de condensación ni nódulos sospechosos. Ya no son evidentes las imágenes de trombosis subsegmentarias para el segmento basal posterior del lóbulo inferior derecho ni tampoco a las descritas en segmento basal posterior izquierdo. Persiste la trombosis conocida de la vena yugular derecha, en relación al catéter de quimioterapia. Los restantes grandes vasos torácicos de calibre y trayecto conservado. Placas de ateroma mixtos en el cayado aórtico. Corazón de tamaño normal. Derrame pericárdico laminar. No se identifican adenopatías hiliares, mediastínicas, axilares. Hernia hiatal por deslizamiento, con ascenso de parte del fundus gástrico de hasta 48 mm. Leve aumento de volumen de la glándula tiroides, sin cambios. Esqueleto óseo evaluado sin lesiones traumáticas ni destructivas evidentes.
IMPRESIÓN: Estudio sin evidencias de diseminación intratorácica. Resolución del tromboembolismo pulmonar segmentario y subsegmentario de ambas bases pulmonares. Hernia hiatal por deslizamiento.